TC de tórax
Hallazgos: Tráquea y bronquios principales permeables, de calibre normal. Moderado derrame pleural bilateral de densidad líquida que determina atelectasia pasiva de los segmentos basales del ambos lóbulos inferiores. Quistes pulmonares (3) de hasta 10 mm en lóbulo medio y ambos lóbulos inferiores. No identifico focos condensación ni neumotórax. No se observa linfonodos mediastínicos mayores de 10 mm. Corazón de tamaño normal. Sin derrame pericárdico. Grandes vasos mediastínicos de trayecto y calibre normal. Ateromatosis aortocoronaria y vasos supraaórticos. Esqueleto torácico sin lesiones infiltrativas ni traumáticas evidentes. Cambios degenerativos de columna vertebral.
Impresión diagnóstica: Derrame pleural bilateral moderado. Ateromatosis aortocoronaria y de vasos supraaórticos.